TOMOGRAFÍA COMPUTADA DE TÓRAX
DESCRIPCIÓN DE HALLAZGOS: Examen técnicamente adecuado, con buena opacificación de la arteria pulmonar y sus ramas. No se observan defectos de llene en el árbol arterial pulmonar compatibles con trombos. Tronco de la arteria pulmonar de 27 mm de diámetro. Cámaras cardiacas de tamaño conservado, con relación VD/VI < 1. Ateromatosis cálcica de arteria coronarias. Calcificación de válvula aortica Grandes vasos mediastínicos de diámetro conservado, con múltiples placas calcificadas e hipodensas en vasos supra aórticos, arco aortica y aorta descendentes. No se observan linfonodos mediastínicos mayores a 10 mm de diámetro menor. Leve derrame pleural derecho. Árbol traqueo-bronquial principal permeable. Pulmones adecuadamente insuflados, sin imágenes de condensación. Opacidades nodulares en ambos lóbulos inferiores y superiores y lóbulo medio. Engrosamiento septal periférico y peribroncovascular bilateral. Enfisema centrolobulillar y paraseptal. Cambios degenerativos en la columna dorsal Leve dilatación de la vía biliar, mide 9.6 mm en el colédoco, sin un factor obstructivo evidente por este método
IMPRESIÓN: Examen sin evidencias de tromboembolismo pulmonar. Engrosamiento intersticial que puede estar en el contexto de edema. Leve derrame pleural derecho. Nódulos pulmonares bilaterales, inespecíficos. Pueden estar en el contexto de enfermedad inflamatorio-infecciosa. Enfisema pulmonar. Ateromatosis aortica y coronaria. Leve dilatación de la vía biliar extra hepática sin un factor obstructivo por este método